TC de tórax
Descripción de hallazgos: Vía aérea central permeable. No se observa focos de condensación ni nódulos sospechosos. Superficies pleurales sin alteraciones. Corazón de tamaño normal. No se observa derrame pericárdico. Grandes vasos mediastínicos de trayecto habitual. Pequeño aneurisma sacular del arco aórtico, con una placa parcialmente calcificada con signos de ulceración. Placas de ateroma parietales en la aorta descendente. No se observa adenopatías mediastínicas, hiliares ni axilares. No se observa lesiones óseas traumáticas ni infiltrativas evidentes. Espondilosis dorsal con formación de puentes óseos. Signos de daño hepático crónico, con lesión focal hipervascular de 10 mm, en el segmento VI. Colelitiasis.
Impresión diagnóstica: Estudio sin evidencia de diseminación intratorácica del primario conocido. Ateromatosis aórtica con pequeño aneurisma sacular del arco aórtico. Signos de daño hepático crónico con lesión focal hipervascular en segmento VI. Colelitiasis.